TOMOGRAFÍA COMPUTADA DE TÓRAX
HALLAZGOS: Árbol traqueo-bronquial principal permeable. Pulmón derecho sin imágenes de condensación. Nódulo sólido de 17 mm en el segmento apical del lóbulo superior derecho, de bordes espiculados. Otro pequeño nódulo sólido de 4 mm en el lóbulo medio (imagen 164). Severo derrame pleural izquierdo determina atelectasia pasiva de la língula y lóbulo inferior. Corazón de tamaño normal. No se observa derrame pericárdico. Calcificaciones coronarias. Grandes vasos mediastínicos de trayecto y calibre normales. Ateromatosis calcificada aórtica y de vasos supraaórticos. No se observan linfonodos mediastínicos aumentados de tamaño. Esqueleto torácico sin lesiones óseas traumáticas ni infiltrativas evidentes.
IMPRESIÓN: Nódulo pulmonar derecho de aspecto sospechoso. Indispensable estudio histológico. Severo derrame pleural izquierdo con atelectasia secundaria de la língula y lóbulo inferior. Ateromatosis calcificada aórtica, coronaria y de vasos supraaórticos.